TC de tórax
Hallazgos: Vía aérea principal permeable, con algunas secreciones en la tráquea y traqueoceles postero laterales derechos. Pulmones poco insuflados y con artefacto de movimiento. En éstas condiciones no se observan focos de condensación ni nódulos sospechosos. Atelectasias en segmentos basales posteriores de ambos lóbulos inferiores. Atelectasia del segmento lingular inferior de morfología algo nodular. Derrame pleural bilateral moderado, sin signos de organización. Tronco de arteria pulmonar aumentada de calibre, mide 39 mm. Aorta de calibre conservado, con ateromatosis. Corazón aumentado de tamaño a expensas de cavidades izquierdas. Calcificaciones en el plano valvular aórtico y arterias coronarias coronaria. Pericardio fino, sin derrame. Adenopatías mediastínicas paratraqueales inferiores derechas e izquierdas, de de 15 mm. Pequeños adenopatías epipericárdicas de 7 mm. No se observan lesiones óseas destructivas en el esqueleto torácico. En segmentos visibles del abdomen se aprecian signos de daño hepático crónico, varices periesofágicas, esplenomegalia y colelitiasis
Impresión: Derrame pleural bilateral moderado. Cardiomegalia, con dilatación de cavidades izquierdas. Esclerosis valvular aórtica. Ateromatosis aórtica, coronaria y de vasos supraaórticos. Dilatación del tronco de la arteria pulmonar que puede representar hipertensión pulmonar. Adenopatías mediastínicas, inespecíficas.